TC de tórax
Hallazgos: Árbol tráqueo-bronquial principal permeable. Grandes vasos mediastínicos de trayecto y calibre normal. Pulmones bien insuflados, sin sombras de condensación. Imagen aislada de enfisema paraseptal en el lobulo superior izquierdo. Nódulos calcificados a nivel de LSI Al menos cuatro nódulos sólidos no calcificados en el segmento apico posterior del LSI, el mayor de aproximadamente 7 mm. Un número similar de nódulos se observa en el segmento apical del lobulo superior derecho. No se observa derrame pleural. No se observa linfonodos mediastínicos aumentados de tamaño. Corazón de tamaño normal.
Impresión diagnóstica: Nódulos pulmonares calcificados de aspecto benigno. Nódulos pulmonares sólidos no calcificados de naturaleza indeterminada en los lobulos superiores.